Hallazgos:
Árbol traqueo-bronquial principal permeable. Tubo traqueal con extremo distal a 18 mm de la carina. Han disminuido significativamente las opacidades en vidrio esmerilado de ambos campos pulmonares. Atelectasias casi completas de los lóbulos inferiores y atelectasia subsegmentaria lingular. Atelectasia parcial del segmento anterior del lóbulo superior izquierdo. Cisura accesoria en el mismo lóbulo. No se observan nódulos. Moderado derrame pleural bilateral, mayor a derecha, de mayor cuantía que en estudio previo, con densidad de agua, sin signos de loculación. Pericardio sin alteraciones. Corazón de tamaño normal. Calcificaciones coronarias. Grandes vasos mediastínicos de trayecto y calibre normales. Ateromatosis calcificada del arco aórtico. Catéter yugular derecho y subclavio izquierdo con sus extremos distales en vena cava superior. No se observa linfonodos mediastínicos aumentados de tamaño. Adenopatías axilares bilaterales, mayores a derecha de hasta 22 mm. Esqueleto torácico sin lesiones agresivas. Sonda enteral con extremo distal en fondo gástrico. Leve ascitis. Nódulos hepáticos hipodensos de aspecto quístico.

Impresión:
Disminución significativa de las opacidades en vidrio esmerilado de ambos campos pulmonares. Moderado derrame pleural bilateral, de mayor cuantía. Ateromatosis aórtica y coronaria. Adenopatías axilares. Leve ascitis.